Descripción de hallazgos:
Árbol traqueo-bronquial principal permeable. No se observa imágenes de condensación. Nódulo pulmonar en segmento medial de lóbulo medio derecho de 3 mm, sin cambios. No se observa nuevos nódulos pulmonares. Áreas de enfisema pulmonar izquierdo, ya descrito en exámenes previos. Superficies pleurales y pericárdicas sin alteraciones. Corazón de tamaño normal. Grandes vasos mediastínicos de calibre y trayecto normales. Aorta presenta placas hipodensas y calcificadas. Persiste disminución de calibre de la vena cava superior intrapericárdica, sin cambios. Catéter reservorio en región pectoral derecho con extremo distal en vena cava superior. No se observa linfonodos mediastínicos aumentados de tamaño. Espondilosis dorsal, no se observa lesiones traumáticas ni infiltrativas.

Impresión:
Nódulo sólido del lóbulo medio, estable. Mínimo enfisema pulmonar izquierdo. Ateromatosis aórtica.